INFORME DE TC DE TÓRAX

DESCRIPCIÓN DE HALLAZGOS:
Examen técnicamente adecuado, con buena opacificación de la arteria pulmonar y sus ramas. No se observan defectos de llene en el árbol arterial pulmonar compatibles con trombos. Tronco de la arteria pulmonar de 24 mm de diámetro. Cámaras cardiacas izquierdas aumentadas de tamaño, con relación VD/VI < 1. Placas de ateroma parcialmente calcificadas en aorta, coronarias y origen de troncos supraaórticos. No se observan linfonodos mediastínicos aumentados de tamaño. Superficies pleurales y pericardio sin alteraciones. Vía aérea principal permeable. Bronquiectasias cilíndricas bilaterales de predominio en los segmentos basales posteriores y laterales de ambos lóbulos inferiores, algunas de ellas con impactaciones mucosas. Pulmones adecuadamente insuflados, sin imágenes de condensación. Algunos focos de vidrio esmerilado en ambos segmentos basales posteriores. Nódulos centrolobulillares con algunas imágenes de árbol en brote en el lóbulo superior derecho Deformidad de arcos posteriores de la parrilla costal izquierda.

IMPRESIÓN:
Examen sin evidencias de tromboembolismo pulmonar. Bronquiectasias cilíndricas bilaterales. Signos de bronquiolitis respiratoria. Focos de vidrio esmerilado bilaterales sugerentes de un proceso inflamatorio-infeccioso. Ateromatosis aortocoronaria y de troncos supra aórticos.